TC de tórax

Descripción de hallazgos:
Árbol traqueo-bronquial principal permeable. Pulmones adecuadamente insuflados, sin imágenes de condensación ni nódulos. Superficies pleurales y pericardio sin alteraciones. Corazón de tamaño normal. Grandes vasos mediastínicos de trayecto y calibre normales. Mínima cantidad de pneumomediastino caracterizado por tres burbujas de aire peri esofágicas de 3 mm de diámetro a nivel subcarinal. No se observan linfonodos mediastínicos aumentados de tamaño. No se observan signos de neumotórax Esqueleto torácico sin lesiones, aunque impresiona existir una disminución de amplitud del diámetro torácico antero-posterior, sugerente de pectum excavatum,

Impresión diagnóstica:
Mínimo pneumomediastino posterior.